Hallazgos: El compromiso pulmonar difuso no presenta cambios significativos al comparar con estudio previo. Se comparan los nódulos ubicados en los siguientes segmentos, algunos de los cuales correspondían solo a opacidades nodulares en examen anterior: (entre paréntesis la medición de examen previo) · Posterior del lóbulo inferior derecho, de 6.1 mm (4.9 mm). · Superior del lóbulo inferior izquierdo, de 6 mm (4 mm). · Lateral del lóbulo inferior izquierdo, de 5 mm (3 mm). Se ha hecho evidente también la aparición de otros nódulos pulmonares que no eran visibles en examen anterior. No se observan focos de consolidación pulmonar. Superficies pleurales normales. Grandes vasos de configuración normal. Circulación sin variaciones. Linfonodos mediastínicos de tamaño normal.
Impresión: Compromiso pulmonar difuso sin variaciones significativas. Aumento de tamaño de opacidades nodulares y nódulos pulmonares al comparar con estudio anterior.